TOMOGRAFÍA COMPUTADA DE TÓRAX

HALLAZGOS:
Derrame pleural bilateral de moderada cuantìa. Foco de condensación en ambos lóbulos inferiores posiblemente por fenómenos atelectásicos secundarios al derrame. El árbol traqueobronquial principal se observa permeable. Tubo endotraqueal en posición adecuada. No observo linfonodos mediastínicos aumentados de tamaño. Cámaras cardiacas de tamaño dentro de rangos normales. Sonda nasoenteral avanzada hasta primera porción del duodeno.